TC de tórax
Descripción de hallazgos: Tráquea y bronquios de calibre normal, permeables. Secreciones traqueales. Áreas de leve enfisema pulmonar sin variación. Banda pleuroparenquimatosa con bronquiectasias cilíndricas en lóbulo medio y en menor medida lóbulo superior ipsilateral asociado a algunos tapones mucosos y leve rellene bronquiolar distal, de mayor cuantía respecto del control previo. Persisten bandas atelectásicas subsegmentarias en lóbulo superior derecho, língula y ambos lobulos inferiores, sin variación. No se han agregado lesiones nodulares pulmonares. No hay evidencias de derrame pleural. Corazón de tamaño normal. Arteria pulmonar de calibre conservado. Aorta de calibre y trayecto normal, con placa ateroma calcificadas paredes. Catéter subclavio izquierdo tal en vena braquiocefálica. No se han agregado adenopatías en mediastino. No se observan lesiones óseas destructivas. Fractura por insuficiencia con acuñamiento anterior del cuerpo vertebral de L1, sin variación.
Impresión: Control Ca de páncreas. Examen sin evidencia diseminación al tórax. Enfisema pulmonar sin cambios. Incremento del rellene bronquiolar distal en lóbulo medio y en menor medida a lóbulo superior derecho, que corresponde a enfermedad de la vía aérea pequeña en evolución. Resto sin variación.